HALLAZGOS: Vía aérea principal permeable, con un leve aumento de calibre de la tráquea. Engrosamiento pleural que compromete principalmente los lóbulos superiores y, en menor medida, lóbulo medio y língula, asociado opacidades parenquimatosas periféricas mal delimitadas, que determinan leve retracción del parénquima y los bronquios adyacentes y se acompañan de escasas densidades centrolobulillares. No se observa derrame pleural. No se observa nódulos pulmonares sospechosos. Algunos pequeños nódulos calcificados bilaterales, benignos. Grandes vasos mediastínicos de calibre conservado.Placas de ateroma mixtas parietales en aorta descendente. Corazón de tamaño normal. Linfonodos mediastínicos de tamaño normal. No se observa adenopatías axilares. Completa calcificación de la pared vesicular. Esqueleto torácico sin lesiones destructivas.
IMPRESIÓN DIAGNÓSTICA: Compromiso pleuropulmonar bilateral de predominio superior. Considerar fibroelastosis pleuropulmonar. Ateromatosis aórtica. Vesícula en porcelana.